Informe de TC de tórax
Descripción de hallazgos: Árbol traqueo-bronquial principal permeable. Pulmones adecuadamente insuflados, sin imágenes de condensación. Leve enfisema paraseptal en lóbulos superiores pulmonares. Escasas áreas de retículo y vidrio esmerilado en el aspecto posterior de ambos lóbulos inferiores que no se modifica con el prono, que no han variado significativamente respecto a estudio previo. Persiste nódulo de 5 mm en el lóbulo inferior izquierdo (imagen 203), sin cambios. Superficies pleurales y pericardio sin alteraciones. Corazón de tamaño normal. Ateromatosis calcificada de aorta, coronarias y troncos supraaórticos. Grandes vasos mediastínicos de trayecto y calibre normales. No se observan linfonodos mediastínicos aumentados de tamaño. Esqueleto torácico sin lesiones traumáticas ni infiltrativas evidentes.
Impresión: Nódulo pulmonar izquierdo, sin cambios respecto a estudio previo.